TC DE TÓRAX

HALLAZGOS:
Tubo endotraqueal de posición alta a 72 mm. de la carina. Tráquea y bronquios principales permeables, contenido espumoso ocupando parcialmente el lumen de la tráquea y el bronquio derecho. Extensas secreciones bronquiales en el tercio inferior del tórax y en el bronquio fuente derecho que se extienden hacia la región proximal del segmento anterior del lóbulo superior derecho. Opacidades centrolobulillares en árbol en brote parcheadas en segmentos basales de ambos lóbulos inferiores, y la língula, aunque de menor extensión que en estudio previo. El tapón mucoso del bronquio del lóbulo inferior derecho ya no es visible, la condensación del lóbulo inferior derecho prácticamente se ha resuelto, no se observan opacidades pulmonares nuevas. El derrame laminar derecho persiste sin variación. No hay neumotórax. Corazón aumentado de tamaño, aorta y arteria pulmonar de calibre normal, moderada calcificación del arco aórtico, y severa calcificación coronaria. No observo adenopatías mediastínicas.

IMPRESIÓN:
Moderada cantidad secreciones traqueo bronquiales, en relación al estudio de enero se ha repermeabilizado el bronquio lobar inferior derecho, se ha resuelto la condensación del lóbulo inferior derecho. Han disminuido los focos de bronquiolitis bilaterales. No hay opacidades pulmonares nuevas. Derrame laminar derecho, estable.